Informe de TC de tórax
Descripción de hallazgos: Tráquea y bronquios de calibre normal, permeables. No se identifican lesiones nodulares pulmonares sospechosos ni focos de condensación. Tenues opacidades subpleurales en vidrio esmerilado en el aspecto medial posterior de ambos lóbulos inferiores. No se observa derrame pleural. Corazón de tamaño normal. Pericardio fino, sin derrame. Tronco de la arteria pulmonar de calibre normal, mide 26 mm. Aorta de calibre normal, con escasas placas de ateroma parcialmente calcificada en el cayado y aorta descendente. Tronco vasculares supraaórticos de calibre conservado, con pequeña placa ateromatosa calcificada en arteria subclavia izquierda. No se identifican adenopatías en mediastino. No se observa lesiones óseas destructivas en esqueleto torácico. Cambios degenerativos de la columna dorsal. Aumento de densidad del tejido celular subcutáneo y engrosamiento del plano dermo-epidérmico en la pared anterior y superior del tórax. No se identifican colecciones.
Impresión diagnóstica: Imágenes en vidrio esmerilado en áreas dependientes pueden corresponder a opacidades por decúbito o bien signos incipientes de compromiso intersticial. Se sugiere controlar con adquisiciones en prono una vez resuelto el cuadro actual. Cambios de aspecto inflamatorio en relación a la piel y plano celular subcutáneo anterosuperior del tórax. Leve ateromatosis aórtica y de vasos supraaórticos.